Informe de TC de tórax
Hallazgos: Insuficiencia aórtica y mitral, dilatación aorta ascendente. Hallazgos. Aorta torácica permeable, sin flap de disección ni hematoma intramural. Presenta placas de ateroma parcialmente calcificadas parietales difusas. Troncos supraaórticos permeables y de calibre conservado. Arterias subclavias permeables, sin placas significativas, elongadas. El origen de las arterias coronarias es normal. Válvula aórtica tricúspide. Las medidas de la aorta son las siguientes (en mm): Plano valvular: 27 x 30. Región sinusal: 44 x 45 x 45 Unión sino tubular: 40 x 40. Aorta ascendente proximal 41 x 42. Arco transverso 33 x 34 Istmo: 28 x 32. Aorta descendente: 27 x 28 Corazón aumentado de tamaño a expensas de las cámaras izquierdas, especialmente la aurícula. El VI tiene un diámetro final diastólico de 59 mm y final sistólico de 34 mm, la pared septal y lateral mide 10 mm. También está dilatada la aurícula derecha. No se observa derrame pericárdico. La aurícula izquierda tiene un área en 4 cámaras de 70 cm². Tronco arterial pulmonar permeable, mide 41 mm. De la atención pequeño calibre de las ramas de la arteri. a pulmonar segmentario del lóbulo inferior derecho. No se observa derrame pleural ni adenopatías. Vía aérea principal permeable. Engrosamiento difuso las paredes bronquiales. Enfermedad pulmonar difusa caracterizada por bronquiectasias y bronquiolectasias por tracción, de predominio basal, asociadas a retículo y vidrio esmerilado, con algunos quistes, sin panalización como rasgo predominante, con osificaciones dendriformes en esta misma distribución. Focos de condensación peribroncovasculares de bordes mal definidos que determinan leve dilatación bronquiolar, periférico en el lóbulo superior izquierdo y en el segmento basal lateral del lóbulo inferior izquierdo. Nódulo pulmonar sólido de 9 mm adyacente a superficie pleural en el segmento basal lateral del lóbulo inferior izquierdo (imagen 251). Otros nódulos sólidos más pequeños aislados bilaterales. Leve enfisema pulmonar paraseptal. Sin lesiones óseas de aspecto agresivo.
Impresión: Dilatación de raíz aórtica y aorta ascendente. Acentuada dilatación de cámaras cardíacas izquierdas. Signos de hipertensión pulmonar. Ateromatosis aortocoronaria. Enfermedad pulmonar difusa fibrosante, con patrón de probable UIP. Focos de condensación del pulmón izquierdo, que pueden ser de origen inflamatorio o neoplásico. Leve enfisema pulmonar. Nódulo pulmonar sólido de naturaleza indeterminada basal izquierdo.